Informe de TC de tórax

Hallazgos:
Árbol traqueo bronquial principal permeable. Hay presencia de secreciones ocupando parte del lumen del bronquio derecho y algunos bronquios segmentarios. La opacidad focal visible en radiografía previa corresponde a una banda parenquimatosa atelectásica que compromete segmentos basales del lóbulo inferior derecho, también se observa atelectasia pasiva en segmentos basales del lóbulo inferior izquierdo. Pequeña bula subpleural apical izquierda de 10 mm. No se observa masas pulmonares. Acentuada proliferación osteofítica en primeras articulaciones costo-esternales. Mínimo derrame pleural bilateral. Ambos hemidiafragmas se encuentran elevados, por presencia de ascitis. En los cortes que incluye abdomen se advierte signos de daño hepático crónico y una voluminosa lesión calcificada del lóbulo hepático izquierdo. La aorta y la arteria pulmonar presentan calibre normal. Corazón de tamaño normal. No observo alteraciones pericárdicas. Se observan linfonodos paratraqueales inferiores de hasta 10 mm de diámetro menor.

Impresión diagnóstica:
Atelectasia bibasal, mayor a derecha. Mínimo derrame pleural bilateral. Leve aumento de tamaño de linfonodos mediastínicos.